Informe de TC de tórax
Descripción de hallazgos: Tubo de traqueostomía a 35 mm de la carina. Secreciones en tráquea y bronquios principales, con ocupación completa de los bronquios lobares inferiores. Atelectasia y condensación parcial de los lóbulos inferiores. No se identifica derrame pleural ni nódulos pulmonares sospechosos. Corazón de tamaño normal. Mínima cantidad de líquido pericárdico. Grandes vasos mediastínicos de calibre conservado. Tronco de la arteria pulmonar mide 28 mm. No se identifican linfonodos mediastínicos aumentados de tamaño. Esqueleto óseos sin lesiones destructivas. Extensas calcificaciones en relación a clavículas y primeras articulaciones costoesternales.
Impresión: Atelectasia y condensación parcial de lóbulos inferiores, con signos de obstrucción bronquial, posiblemente por secreciones.